Tomografía computada de tórax
Hallazgos: Examen técnicamente adecuado, con buena opacificación de la arteria pulmonar y sus ramas. Defectos de llene para los segmentos basales de los lóbulos inferiores, más evidente a derecha. Tronco de la arteria pulmonar de 27 mm de diámetro. Cámaras cardiacas de tamaño conservado, con relación VD/VI menor a 1. Grandes vasos mediastínicos sin alteraciones. Adenopatía hiliar derecha de 9 mm. No se observa derrame pleural. Placa de engrosamiento pleural en lóbulo inferior derecho, inespecifica. Pericardio sin alteraciones. Árbol traqueo-bronquial principal permeable. Pulmones adecuadamente insuflados, sin imágenes de condensación ni nódulos sospechosos. Esqueleto torácico sin lesiones traumáticas ni infiltrativas evidentes. Nódulos tiroideos derechos, de hasta 21 mm
Impresión: Signos de tromboembolismo pulmonar de ramas segmentarias bilateral, sin evidencias de sobrecarga ventricular derecha. Nódulos tiroideos derechos.